TC de tórax
Descripción de hallazgos: Tráquea y bronquios permeables, de calibre conservado. Secreciones en la tráquea y bronquiales. Enfisema pulmonar centrolobulillar y paraseptal mayor de los lóbulos superiores. No se observan focos de condensación. En el LID se observan dos opacidades nodulares de 5 mm (imagen 119 y 112). Nódulo de 4 mm en LSI (imagen 59). Nódulo de 3 mm en la língula, aparentemente calcificado. Superficies pleurales normales. Grandes vasos del mediastino de trayecto y calibre normal. Placas de calcio en la pared aórtica. Corazón de tamaño normal. No se observan adenopatías hiliares o mediastínicas. No se observan lesiones óseas.
Impresión: Pequeños nódulos pulmonares de naturaleza indeterminada. Enfisema pulmonar. Aterosclerosis aórtica.